TC de tórax

Descripción de hallazgos:
Árbol traqueo-bronquial principal permeable. No se observan imágenes de condensación ni nódulos sospechosos. Bandas atelectásicas subsegmentarias bibasales. Superficies pleurales y pericardio sin alteraciones. Corazón de tamaño normal. Ateromatosis coronaria. Grandes vasos mediastínicos de trayecto y calibre normales. Ateromatosis aórtica. No se observan linfonodos mediastínicos aumentados de tamaño. En el esqueleto torácico, se observan lesiones líticas de aspecto agresivo, con componente de partes blandas, las mayor de ellas ubicada en el sexto arco costal posterior derecho, de aproximadamente 96 x 27 mm en sus ejes principales, con bordes bien definidos y componente de partes blandas, que reemplaza y expande el hueso interrumpiendo la cortical. En el manubrio esternal, elementos posteriores de T 7 y apófisis espinosa de T 8 se observan otras lesiones de similares características. Cambios degenerativos a nivel de la columna lumbar. Asimetría de la glándula tiroides con mayor tamaño del lóbulo derecho.

Impresión:
Lesiones líticas de aspecto agresivo en las ubicaciones antes descritas, que por sus características podrían corresponder a metástasis o plasmocitomas. Ateromatosis aorto-coronaria.